INFORME DE TC DE TÓRAX

DESCRIPCIÓN DE HALLAZGOS:
Árbol tráqueo-bronquial principal permeable. Con tubo endotraqueal cuyo extremo distal se encuentra a 5,2cm de la carina. Grandes vasos mediastínicos de trayecto normal. El tronco de la arteria pulmonar mide 30 mm, sin cambios con respecto a examen previo. Pulmones bien insuflados. Condensación y atelectasia del lóbulo inferior izquierdo. Derrame pleural leve a derecha y moderado a izquierda. No se observa linfonodos mediastínicos aumentados de tamaño. Corazón de tamaño normal.

IMPRESIÓN:
Derrame pleural bilateral mayor a izquierda. Condensación y atelectasia del lóbulo inferior izquierdo. Aumento de calibre del tronco de la arteria pulmonar sin variaciones con respecto a estudio previo.